Informe de TC de tórax

Hallazgos:
Árbol traqueo-bronquial principal permeable. Pulmones sin imágenes de condensación. Fino retículo subpleural en el pulmón derecho, mayor hacia la base. Nódulo en segmento basal posterior del lóbulo inferior derecho de 6 mm (imagen 271). Nódulo calcificado de 7 mm en el lóbulo inferior izquierdo, benigno. Superficies pleurales y pericardio sin alteraciones. Aumento de tamaño relativo de las cámaras cardíacas derechas. Calcificación del anillo mitral. Calcificación en la raíz aortica y de arterias coronarias. Aorta de trayecto y calibre normales. Tronco de la arteria pulmonar de calibre aumentado hasta 35 mm. No se observan linfonodos mediastínicos aumentados de tamaño. Algunos linfonodos retrocrurales derechos de hasta 7 mm. Linfonodos calcificados hiliares izquierdos. Esqueleto torácico sin lesiones infiltrativas evidentes. Secuelas de fracturas costales derechas. Pequeño nódulo hipodenso tiroideo derecho.

Impresión:
Signos tomográficos de hipertensión pulmonar. Algunos elementos de enfermedad pulmonar intersticial inicial. Nódulo pulmonar derecho de naturaleza indeterminada. Ateromatosis aortica y arterias coronarias.